Informe de TC de tórax
Hallazgos: Arteria pulmonar permeable, de calibre normal, mide 27 mm a nivel del tronco, adecuadamente contrastada. No se observan defectos de llene sugerentes de tromboembolismo pulmonar. Aorta de calibre normal. Corazón de tamaño normal. Leve a moderado derrame pericardico. No se observan adenopatías mediastínicas. Traquea y bronquios principales permeables. Pulmones bien insuflados, no se observan focos de condensación ni masas pulmonares. Atelectasias subsegmentarias posteriores bilaterales. No se observa derrame pleural. Incidentalmente se observa aumento de atenuación de la grasa peripancreatica.
Impresión diagnóstica: Examen negativo para tromboembolismo pulmonar. Leve a moderado derrame pericardico. Aumento de atenuación de la grasa peripancreatica que pudiera ser secundaria a pancreatitis. Correlacionar con examenes de laboratorio